TC DE TÓRAX
HALLAZGOS: En el parénquima persisten los signos de fibrosis pulmonar sin cambios al comparar con estudio previo. Han disminuido significativamente las opacidades en vidrio esmerilado que se observaban en estudio anterior. No se han agregado otras opacidades pulmonares. Superficies pleurales normales. Grandes vasos de configuración y calibre normal. Corazón de tamaño normal. Calcificaciones en el anillo de la válvula mitral. Leve engrosamiento pericárdico. Linfonodos mediastínicos de tamaño normal.
IMPRESIÓN: Enfermedad pulmonar intersticial con fibrosis, sin cambios al comparar con estudio anterior. Disminución de las opacidades en vidrio esmerilado visibles en estudio previo. Ateromatosis aórtica.